TC de tórax

Descripción de hallazgos:
Examen técnicamente adecuado, con buena opacificación de la arteria pulmonar y sus ramas. Defecto d llene parcial en la rama lobar inferior derecha, compatible con trombosis. Tronco de la arteria pulmonar dilatado, mide 40 mm de diámetro. Resto de los grandes vasos mediastínicos de trayecto y calibre normales. Ateromatosis aórtica y de vasos supraaórticos. Vena yugular derecha con trombo parcial adherido a la pared, posiblemente en el trayecto de un catéter venoso previo, con una longitud de 33 mm. Cámaras cardiacas de tamaño conservado, con relación VD/VI < 1. Calcificaciones parietales coronarias y del plano valvular aórtico. Clips quirúrgicos de revascularización miocárdica. Leve derrame pericárdico. Colección pericárdica de paredes definidas, anterior a la raíz aórtica, de 40 x 23 mm de diámetros mayores axiales. No se observan linfonodos mediastínicos aumentados de tamaño. Moderado derrame pleural izquierdo y leve a derecha. Árbol traqueo-bronquial principal permeable. Atelectasias parciales en porciones declives de ambos lóbulos superiores e inferior derecho, y atelectasia total del lóbulo inferior izquierdo. No se identifican imágenes de condensación ni nódulos pulmonares sospechosos. Dehiscencia esternal con alambres de esternotomía ubicados en un hemiesternón, con separación de los componentes de aproximadamente 15 mm, en donde se visualiza una colección líquida de aproximadamente 15 x 34 x 191 mm.

Impresión diagnóstica:
Tromboembolismo pulmonar agudo de rama lobar inferior derecha, sin sobrecarga ventricular derecha. Trombosis parcial en la vena yugular derecha. Dilatación del tronco de la arteria pulmonar. Atelectasias total del lóbulo inferior izquierdo y parcial en porciones declives de los demás lóbulos. Derrame pleural bilateral, moderado a izquierda y leve a derecha. Leve derrame pericárdico. Colección pericárdica anterior a la raíz aórtica. Dehiscencia esternal con colección líquida entre ambos hemiesternones. Ateromatosis aórtica, supraaórtica y coronaria.